TC de tórax
Descripción de hallazgos: Ascenso del hemidiafragma izquierdo. Árbol traqueobronquial principal permeable. No se observa focos de condensación. Opacidad nodular focal subsólida mixta en el segmento posterior del lóbulo superior derecho de 15 mm (imagen 87). Atelectasia parcial del lóbulo inferior izquierdo. Bandas atelectásicas subsegmentarias del lóbulo inferior derecho, lóbulo medio y língula. Superficies pleurales en pericardio sin alteraciones. Corazón de tamaño aumentado a expensas de la aurícula izquierda. Aumento de grosor de las paredes del VI. Catéter venoso central derecho con extremo distal en vena cava superior. Diminución de calibre de la vena yugular interna derecha y del segmento proximal de la vena subclavia derecha, que se extiende hasta la confluencia de la venas braquiocefálicas, con calcificaciones, asociado a la presencia de vasos venosos colaterales. El resto de los grandes vasos mediastínicos permeables. Prótesis de fístula en el segmento proximal del brazo derecho, en relación a la vena subclavia, presenta una colección líquida adyacente a aproximadamente 22 x 20 mm. El tronco de la arteria pulmonar mide 32 mm. Placas ateromatosas calcificadas en la aorta y en el origen de los vasos supraaórticos. Calcificaciones en las arterias coronarias. Linfonodos cervicales inferiores izquierdos y mediastínicos levemente aumentados de tamaño. Esqueleto torácico con alteración difusa la densidad, en contexto de enfermedad renal crónica. No se observan lesiones infiltrativas evidentes.
Impresión diagnóstica: Signos de trombosis venosa crónica yugular interna y subclavia derecha, según lo descrito. Opacidad nodular focal subsólida del lóbulo superior derecho de naturaleza indeterminada. Se sugiere controlar. Atelectasia parcial del lóbulo inferior izquierdo. Leve dilatación del tronco arteria pulmonar. Cardiomegalia e hipertrofia ventricular izquierda. Ateromatosis aorto-coronaria. Pequeña colección periprotésica en brazo derecho, que puede ser secundaria a punción.